Informe de TC de tórax
Hallazgos: Árbol traqueo-bronquial principal permeable. Leve enfisema pulmonar centrolobulillar. Opacidades en vidrio esmerilado distribuido en forma difusa bilaterales, asociadas a retículo intralobulillar de predominio subpleural periférico con gradiente ápico basal y bronquiolectasias por tracción de predominio basal y posterior. No se observan signos categóricos de panalización. Banda parenquimatosa apical de aspecto cicatricial derecha. Pequeños focos de relleno alveolar basales posteriores bilaterales. No se observan nódulos sospechosos. Pericardio sin alteraciones. Corazón de aumentado de tamaño a expensas de cavidades izquierdas. Grandes vasos mediastínicos de trayecto y calibre normales. Numerosas placas ateromatosas calcificadas en aorta ascendente y abdominal y en el origen de la arteria braquiocefálica. Adenopatías paratraqueales inferiores de 13 mm a derecha y 10 mm a izquierda. Espondilosis dorsal. Esqueleto torácico sin lesiones traumáticas ni infiltrativas evidentes. Nódulo tiroideo izquierdo calcificado, bocio.
Impresión diagnóstica: Signos de enfermedad intersticial difusa fibrosa, con patrón de probable UIP. Leve enfisema pulmonar. Pequeño focos de relleno alveolar basales que puede ser de origen inflamatorio o estar en el contexto de su enfermedad intersticial. Ateromatosis aórtica y de vasos supraaórticos. Bocio nodular.